TC de tórax
Hallazgos: Adecuada opacificación de la arteria pulmonar y de sus ramas principales, no identificando defectos de llene categóricos sugerentes de tromboembolismo pulmonar. Corazón de tamaño normal, con adecuada relación de las cámaras ventriculares. Tronco de la arteria pulmonar de calibre conservado, mide 22 mm. Vía aérea central principal permeable. Extensos focos de opacidad en vidrio esmerilado, engrosamiento liso de los septos e imágenes de relleno alveolar bilaterales de predominio periférico y hacia ambas bases, con foco de condensación del lóbulo inferior izquierdo. Pericardio sin derrame. No se observa derrame pleural. Aorta torácica de calibre conservado. Algunas adenopatías subcarinales e hiliares bilaterales, la mayor en hilio derecho de 12 mm. Alteración difusa de la densidad ósea, sin identificar lesiones infiltrativas evidentes.
Impresión diagnóstica: Estudio negativo para tromboembolismo pulmonar. Múltiples opacidades pulmonares bilaterales de aspecto inflamatorio infeccioso, acorde con antecedente de referencia. Adenopatías mediastínicas e hiliares bilaterales, posiblemente reactivas.